Tomografía computada de tórax

Hallazgos:
Pulmones hipoinsuflados. Examen técnicamente limitado por artefacto de movimiento respiratorio. Árbol traqueo-bronquial principal permeable. No se observan nódulos sospechosos. Opacidades subpleurales del LID de aspecto atelectásico-cicatricial. Superficies pleurales y pericardio sin alteraciones. Corazón de tamaño normal. Grandes vasos mediastínicos de trayecto y calibre normales. Ateromatosis cálcica de la aorta. No se observan linfonodos mediastínicos mayores a 10 mm. Esqueleto torácico sin lesiones traumáticas ni infiltrativas evidentes. Nódulo calcificado en el lóbulo tiroideo izquierdo. Esteatosis hepática.

Impresión:
Aterosclerosis aórtica.